TC de tórax

Descripción de hallazgos:
Examen limitado por abundante artefacto de movimiento respiratorio y escasa insuflación lograda. Árbol traqueo-bronquial principal permeable. Parénquima pulmonar sin imágenes con aparente opacidad de relleno en el segmento lateral del lóbulo medio. Atelectasias subsegmentarias bibasales. Corazón aumentado de tamaño con crecimiento auricular izquierdo. No se observa derrame pericardico. Dilatación del tronco de la arteria pulmonar, mide 34 mm. Dilatación de la raíz aórtica. Ateromatosis calcificada de la aorta torácica No se observan linfonodos mediastínicos aumentados de tamaño. Ascenso del fongo gástrico y la unión gastroesofágica al mediastino posterior. No se observa derrame pleural Esqueleto torácico sin lesiones.

Impresión:
Cardiomegalia. Dilatación del tronco de la arteria pulmonar y de la raíz aortica. Atelectasias subsegmentarias bibasales. Aparente opacidad de relleno alveolar en el lóbulo medio, inespecífica. Hernia hiatal. Ateromatosis calcificada aortica.